Tomografía computada de tórax
Hallazgos: Adecuada opacificación del tronco de la arteria pulmonar y sus ramas, sin observarse defectos de llenado. Tronco la arteria pulmonar mide 21 mm. Aorta torácica de trayecto y calibre normal. Tráquea y bronquios principales permeables. Traqueocele posterolateral derecho de 11 mm. Nódulos sólidos de 3 mm del segmento lateral del lóbulo medio y de 2 mm del segmento anterior del lóbulo superior derecho, inespecíficos, posiblemente impactaciones mucosas. No se observan focos de condensación pulmonares Ni nódulos de morfología sospechosa No se observa derrame pleural ni neumotórax. Superficies pleurales sin alteraciones. No se observan linfonodos aumentados de tamaño. Caja torácica con morfología de pectus excavatum. Presenta un índice de corrección en espiración de 16% (medido respecto a hemitórax derecho) y un índice de Haller de 4.1. Corazón de tamaño normal, aunque la apófisis xifoides y los cartílagos subxifoideos improntan los tercios medio y apical del VD. Pericardio fino. Esqueleto torácico sin lesiones traumáticas ni destructivas. Muy pequeño nódulo hipodenso tiroideo derecho.
Impresión diagnóstica: Pectus excavatum.